INFORME DE TC DE TÓRAX

HALLAZGOS:
Vía aérea central permeable. Parénquima pulmonar de volumen conservado. Opacidades lineales y ramificadas en lóbulo inferior derecho, consistentes con bronquiolitis. No observo masas pulmonares. Pequeñas opacidades lineales residuales en lóbulo inferior izquierdo. Corazón y vasos mediastino de calibre y trayecto normales. Esclerosis cálcica de la válvula aórtica con calcificación severa. Reservorio subcutáneo pared torácica superior derecha con extremo de catéter en vena cava superior.

IMPRESIÓN:
Sin evidencia de diseminación torácica. Focos de bronquiolitis en lóbulo inferior derecho. Esclerosis cálcica y probable estenosis significativa de la válvula aórtica, requiere estudio complementario con ecocardiografía.